Informe de TC de tórax
Descripción de hallazgos: Numerosos nódulos pulmonares bilaterales de distintos tamaños, los mayores de aproximadamente 9 mm. Adenopatía mediastínica subcarinal de 3,9 cm. Adenopatías mediastinicas aortopulmonares, la mayor de 1,8 cm. Adenopatías mediastinicas prevasculares, la mayor de 1,65 cm. Adenopatías mediastínicas paravertebrales bilaterales de hasta 1,6 cm. Imágenes de trombos parcialmente oclusivos en ambas arterias interlobares y troncos para los lobulos superiores, con extensión parcial hacia ramas segmentarias de ambos lobulos superiores, lobulo medio y lobulos inferiores. Tronco de la arteria pulmonar de calibre normal. Corazón de tamaño normal. Relación VD/VI menor a 1. Árbol tráqueo-bronquial principal permeable. Bronquiectasias cilíndricas y varicosas en el segmento superior del lobulo inferior derecho. No se observa derrame pleural. En los cortes que incluyen abdomen se identifica dos hernias de la línea blanca que contienen asas de colon.
Impresión diagnóstica: Nódulos pulmonares y adenopatías mediastínicas compatibles con enfemedad metastásica. Tromboembolismo pulmonar central y periférico, sin signos de sobrecarga de VD.